Informe de TC de tórax

Hallazgos:
La masa pulmonar del lóbulo inferior derecho permanece sin cambios de morfología ni tamaño, mide 38 x 20 mm, asociada a atelectasia subsegmentaria. El nódulo del segmento superior del lóbulo inferior derecho ha disminuido de tamaño mide 3 x 10 mm. No se identifica la aparición de nuevos nódulos pulmonares. No se observa derrame pleural ni neumotórax. Árbol traqueobronquial principal de calibre conservado y permeable. Aorta torácica de calibre normal, el tronco de la arteria pulmonar mide 33 mm. Corazón de tamaño normal, sin derrame pericárdico. No se identifican linfonodos mediastínicos aumentados de tamaño. Persisten lesiones osteoblásticas no expansivas ni destructivas vertebrales, costales y esternales. Catéter de quimioterapia con extremo en vena cava superior.

Impresión diagnóstica:
Control de neoplasia pulmonar derecha, masa primaria sin variaciones significativas, disminución de tamaño de nódulo pulmonar de lóbulo inferior derecho. Lesiones óseas blásticas costales, esternales y de cuerpos vertebrales sin variaciones. Aumento de calibre de la arteria pulmonar.